TC de tórax

Descripción de hallazgos:
Examen limitado por artefacto de movimiento de la paciente. Adecuada opacificación de la arteria pulmonar y sus ramas. No se observan defectos de llene en el árbol arterial pulmonar compatibles con trombos. Tronco de la arteria pulmonar de 29 mm de diámetro. Cámaras cardiacas de tamaño conservado, con relación VD/VI < 1. Grandes vasos mediastínicos sin alteraciones. No se observan linfonodos mediastínicos aumentados de tamaño. Superficies pleurales y pericardio sin alteraciones. Engrosamiento parietal de la vía aérea, asociado a bronquiectasias cilíndricas en lingula y lóbulo medio, con atelectasias en este ultimo lóbulo.. Se observa áreas parchadas de vidrio esmerilado, bilaterales, con vasos de menor calibre en regiones hipodensas con respecto al parénquima normal. No identifico imágenes de condensación ni nódulos.

Impresión:
Examen sin evidencias de tromboembolismo pulmonar. Patrón en mosaico del parénquima pulmonar, considerar una enfermedad de la vía aérea. De estimarse necesario realizar TC en espiración. Bronquiectasias cilíndricas en lóbulo medio y língula.